Tomografía computada de tórax

Hallazgos:
Tráquea y vía aérea principal permeable, de calibre normal. No se observan focos de condensación pulmonar. Derrame pleural laminar bilateral. Nódulo pulmonar subpleural de 6 mm, completamente calcificado, en el segmento basal anterior derecho del LID Nódulo pulmonar de 7 mm completamente calcificado en el segmento lateral del lóbulo medio. Nódulo de 6 mm en vidrio esmerilado en el segmento anterior del LSD. Corazón aumentado de tamaño, con crecimiento de las cuatro cámaras, predominantemente al lado derecho. Se observa reflujo venoso hepático. Tronco de la arteria pulmonar de 23 mm. Placas ateromatosas calcificadas parietales aórticas y de sus ramas, sin estenosis significativa. Calcificaciones coronarias difusas. Cirugía de revascularización miocárdica. No se observan adenopatías hiliares o mediastínicas.

Impresión:
Cardiomegalia global, con mayor aumento de tamaño de la cámara derecha y reflujo venoso hepático, compatible con insuficiencia cardíaca derecha. Aterosclerosis aórtica y coronaria. Pequeño nódulo pulmonar en el LSD de naturaleza indeterminada. Se sugiere control.